HALLAZGOS:
Traquea y bronquios principales permeables. En el parénquima pulmonar se observan varios nódulos menores de 5 mm, uno de ellos en el segmento apical del lóbulo superior derecho, 3 en el lóbulo medio, uno en el lóbulo superior izquierdo, paracisural y tres en el lóbulo inferior izquierdo. No se observan focos de condensación. Grandes vasos de configuración y calibre conservado. Corazón de tamaño normal. No se observa linfonodos hiliares o mediastínicos aumentados de tamaño.

IMPRESIÓN DIAGNÓSTICA:
Pequeños nódulos pulmonares de aspecto tomográfico indeterminado.